Informe de TC de tórax

Hallazgos:
Árbol traqueobronquial principal permeable. Focos en vidrio esmerilado y algunas condensaciones con patrón perilobulillar que comprometen principalmente la periferia leve en lóbulo superior derecho y língula, con algunas bandas parenquimatosas asociadas, con discreto engrosamiento septal con leve apariencia en empedrado y algunas áreas sugerentes de "halo reverso". Atelectasias segmentarias en zonas dependientes de los lóbulos inferiores. Superficies pleurales y pericardio sin alteraciones. Corazón de tamaño normal. Grandes vasos mediastínicos de trayecto calibre normal. No se identifican linfonodos mayores 10 mm. No se identifican lesiones óseas de aspecto agresivo.

Impresión:
Neumonía multifocal con patrón sugerente de COVID-19. Atelectasias en los lóbulos inferiores.